TC de tórax

Hallazgos:
Árbol traqueo bronquial permeable. Enfisema paraseptal sustancial y centrolobulillar moderado de similar extensión. Se mantiene el engrosamiento septal intralobulillar que se acompaña de opacidades lineales periféricas y algunas bronquiolectasias por tracción. Estos cambios tienen una distribución bilateral, periférica y con gradiente ápico basal, sin cambios significativos respecto al estudio previo. No se observa panalización. Tampoco se identifican nódulos pulmonares sospechosos. Grandes vasos mediastínicos de calibre y trayecto normales. Algunas placas ateromatosas calcificadas, más evidentes en el cayado aórtico. No se observa derrame pleural. Adenopatías paratraqueales inferiores de hasta 11 mm, sin cambios significativos. Corazón de tamaño normal. Esqueleto torácico sin lesiones traumáticas ni infiltrativas evidentes. Aumento difuso de tamaño de la glándula tiroides.

Impresión:
Enfisema pulmonar asociado a fibrosis, estable. Adenopatías mediastínicas, sin cambios. Ateromatosis aórtica. Bocio.